INFORME DE TC DE TÓRAX
DESCRIPCIÓN DE HALLAZGOS: Examen técnicamente adecuado, con buena opacificación de la arteria pulmonar y sus ramas. No se observan defectos de llene endovasculares en el árbol arterial pulmonar. Leve dilatación de cavidades cardiacas derechas, con relación VD/VI > 1y leve abombamiento del septum interventricular hacia la izquierda. No se observa derrame pericárdico. Tronco de la arteria pulmonar de 34 mm de diámetro. Aorta torácica de trayecto y calibre conservados. Catéter venoso central yugular derecho con su extremo en aurícula derecha. Linfonodos mediastínicos de tamaño conservado. Leve derrame pleural bilateral. Condensación atelectásica en lóbulos inferiores asociado al derrame. Engrosamiento bronquial y septal basal. Árbol traqueo-bronquial principal permeable. Pulmones hipoinsuflados, sin imágenes de condensación. Opacidades lineales asociadas a algunas bronquiectasias en ambos ápices pulmonares, mayores a derecha, de aspecto cicatricial. Esqueleto torácico sin lesiones.
IMPRESIÓN: Examen sin evidencias de tromboembolismo pulmonar. Dilatación de cavidades cardiacas derechas, asociado a leve dilatación del tronco de la arteria pulmonar. Signos sugerentes de congestión vascular pulmonar. Leve derrame pleural bilateral. Lesiones de aspecto cicatricial en los ápices pulmonares. /addendum 28-Mar-13 Addendum creado por [NOMBRE] Addendum: Se revisa el examen y se evidencia leve derrame pericárdico.